Informe de TC de tórax

Hallazgos:
Aorta torácica de calibre y trayecto conservados en todos sus segmentos. Presenta algunas placas calcificadas en su pared. Medidas de la aorta: Segmento Medida (mm) Anillo valvular aórtico 19 Porción sinusal 27 Unión sino-tubular 22 Aorta ascendente 24 Arco aórtico transverso 24 Istmo 23 Aorta descendente 21 Aorta infradiafragmática 19 Ramificacion convencional del arco. Vasos arteriales supraaórticos elongados. Placa de ateroma no calcificada en el origen de del arteria subclavia izquierda que produce una estenosis mayor al 75%, en un tramo de 1 cm. Proximal a la emergencia de la vertebral izquierda. Buena representación del trayecto proximal de ambas carotidas y subclavias, arterias vertebrales permeables, con dominancia vertebral derecha. Tronco de la arteria pulmonar de 20 mm de diámetro. Corazón de tamaño normal. Linfonodos mediastínicos de tamaño normal. Linfonodos hiliares bilateralmente aumentados de tamaño, el mayor mide 8 mm. Superficies pleurales y pericardio sin alteraciones. Árbol traqueo-bronquial principal permeable. Contenido mucoso endotraqueal. Densidades en vidrio esmerilado periféricas, subpleurales, bilaterales, algo asimétricas. Nódulo de 4 mm. del segmento basal lateral izquierdo (imagen 124). No se observa focos de condensación. Hernia de Bochdalek izquierda con contenido adiposo. Esqueleto torácico sin lesiones.

Impresión:
Ateromatosis aórtica y de vasos supraaórticos. Estenosis significativa del origen de arteria subclavia izquierda, proximal a la emergencia de arteria vertebral. Leves densidades pulmonares en vidrio esmerilado bilaterales predominantemente periféricas, sugerentes de enfermedad pulmonar intersticial. Linfonodos hiliares bilateralmente aumentados de tamaño.